Hallazgos:
Árbol tráqueo-bronquial principal permeable. Aumento del número y tamaño de los nódulos y masas pulmonares bilaterales, de distribución aleatoria, en particular la de mayor tamaño, ubicada en el lóbulo inferior derecho actualmente mide 69 mm de diámetro máximo (previo 60 mm) (imagen 183/365). Extensos focos de vidrio esmerilado bilaterales, de predominio en ambos lóbulos superiores, de probable origen inflamatorio infeccioso, no presentes en estudio previo, algunos de los cuales se asocian a engrosamiento septal liso. Leve derrame pleural bilateral. Mínimo derrame pericárdico. Corazón de tamaño normal. Grandes vasos mediastínicos de trayecto y calibre normales. Aumento del tamaño y número de las adenopatías mediastínicas e hiliares bilaterales. También han aumentado en número y en tamaño el conglomerado de adenopatías cervicales izquierdas y adenopatías axilares ipsilaterales. Aparición de adenopatías cervicales derechas. Persiste la lesión osteolítica asociada a componente de partes blandas que compromete escápula y cabeza humeral izquierda. Han aparecido nuevas lesiones escleróticas en la rama inferior de la escápula derecha y en los cuerpos vertebrales de T1 y T6. Reservorio de quimioterapia en región pectoral derecha, con catéter con extremo distal aurícula derecha. No se identifica opacificación de las venas yugular interna izquierda y tronco braquiocefálico ipsilateral, que puede estar en contexto de trombosis antigua.

Impresión:
Control de cáncer de colon con aumento del número y tamaño de las metástasis pulmonares y de las adenopatías mediastínicas e hiliares, con mayor compromiso óseo secundario del esqueleto torácico. Aumento del tamaño del conglomerado de adenopatías cervicales izquierdas y de las adenopatías axilares ipsilaterales. Extensos focos de vidrio esmerilado bilaterales, que pueden corresponder a manifestación de un compromiso infeccioso o una reacción pulmonar secundaria a tratamiento farmacológico. Leve derrame pleural bilateral. Mínimo derrame pericárdico.